TOMOGRAFÍA COMPUTADA DE TÓRAX
HALLAZGOS: Se logra adecuada opacificación de arteria pulmonar de sus ramas principales, no identificando defectos de llene sugerentes de tromboembolismo pulmonar. Corazón de tamaño normal, con adecuada relación de las cámaras cardíacas ventriculares. Mínima cantidad de líquido pericárdico, sin cambios significativos. Dilatación del tronco de la arteria pulmonar que mide 35 mm. Tráquea y bronquios fuentes permeables. Derrame pleural bilateral, que ha disminuido significativamente a derecha. Similar severo derrame pleural izquierdo, con drenaje pleural tipo pigtail en base del hemitórax. Ambos presentan densidad líquida, con algunas zonas de contorno convexo en campo pulmonar derecho, que sugieren loculación. Se asocia engrosamiento pleural, con algunas áreas irregulares que son algo mayores hacia el aspecto posterior y basal del campo pulmonar derecho y en la región apical del campo pulmonar izquierdo. Engrosamiento pleural nodular de 15 mm en língula sin cambios. En el pulmón izquierdo persiste la atelectasia completa lobar inferior y parcial de la língula y del lóbulo superior. Mejor insuflación del campo pulmonar derecho, particularmente del lóbulo inferior y medio. Engrosamiento septal pulmonar bilateral asociado a micronódulos bilaterales y focos nodulares de hasta 12 mm en lóbulo inferior derecho, estos últimos que se han hecho evidentes con la reexpansión pulmonar Las numerosas adenopatías cervicales, mediastínicas e hiliares bilaterales, de centro hipodenso, no muestran variación significativa de tamaño. Sonda enteral avanzada a abdomen.
IMPRESIÓN: Examen sin evidencias de tromboembolismo pulmonar. Persiste el extenso derrame pleural izquierdo, con drenaje tipo pigtail en cavidad pleural. Disminución del derrame pleural derecho, actualmente de leve cuantía, sin embargo muestra algunos signos sugerentes de loculación. Compromiso micronodular pulmonar e intersticial bilateral de persistente. Signos de hipertensión pulmonar. Adenopatías cervicales inferiores derechas, mediastínicas e hiliares bilaterales, sin cambios.